Informe de TC de tórax
Antecedentes clínicos: CIA.
Hallazgos: Situs solitus atrial, bronquial y visceral. Retornos venosos pulmonares y sistémicos normales. Concordancia atrio ventricular y ventrículo arterial. Amplia comunicación interauricular tipo ostium secundum de 21 mm de diámetro aproximadamente. Dilatación de ambas aurículas mayor derecha y del VD. VI de tamaño normal. Septo interventricular conservado. Tracto de salida VI sin alteraciones. Nacimiento de las arterias coronarias normales. Válvula aórtica tricuspíde. Aorta torácica de trayecto y calibre conservado, mide 22 mm en la porción ascendente y 18 mm en la descendente. Aumento de calibre del tronco de la arteria pulmonar, mide 31 mm. Pericardio sin alteraciones. En la región visible del parénquima pulmonar no se observan alteraciones.
Impresión: Situs solitus. Amplia comunicación interauricular. Dilatación de cavidades cardíacas derechas. Aumento calibre del tronco de arteria pulmonar compatible con hipertensión pulmonar.